Tomografía computada de tórax
Hallazgos: La arteria pulmonar y sus ramas se opacifican adecuadamente tras la administración de medio de contraste. No se identifica defectos de llenado endoluminales. La relación ventrículo derecho - izquierdo es menor a 1. El tronco de la arteria pulmonar mide 24 mm de diámetro. Corazón de tamaño conservado. No se identifica derrame pericárdico. Aorta y grandes vasos permeables. No se observa linfonodos mediastínicos mayores de 10 mm de diámetro. Parénquima pulmonar sin alteraciones. No se observa derrame pleural. Esteatosis hepática.
Impresión: Examen negativo para TEP. Esteatosis hepática.